Informe de TC de tórax

Hallazgos:
Árbol traqueo-bronquial principal permeable. No se identifica imágenes de condensación ni nódulos. Superficies pleurales y pericardio sin alteraciones. Corazón de tamaño normal. Calcificaciones en arterias coronarias. Grandes vasos mediastínicos de trayecto y calibre normales. No se observa linfonodos mediastínicos aumentados de tamaño. Linfonodos calcificados subcarinales e hiliares izquierdos. Esqueleto torácico sin lesiones óseas destructivas evidentes. Aumento de la cifosis dorsal y leve disminución de altura de cuerpos vertebrales dorsales inferiores. Pectus excavatum.

Impresión:
Estudio sin evidencia de metástasis de primario conocido. Ateromatosis coronaria.